Informe de TC de tórax

Hallazgos:
Las adenopatías cervicales, supraclaviculares, mediastínicos e hiliares derechos han disminuido levemente su tamaño. P.ej. el mayor, de ubicación paraaórtica mide 11 x 24 mm (antes 12 x 28 mm). La adenopatía subcarinal que medía 16 mm, actualmente mide 15 mm. Árbol traqueo-bronquial principal permeable. Bandas atelectásicas bibasales. Pulmones sin imágenes de condensación. No han aparecido nódulos sospechosos. Superficies pleurales y pericárdica sin alteraciones. Corazón de tamaño normal. Grandes vasos mediastínicos de trayecto y calibre normales. Como variante anatomica se identifica origen común de la carótida izquierda y del tronco braquiocefálico. Esqueleto torácico sin lesiones traumáticas ni infiltrativas evidentes. Resto sin cambios.

Impresión:
Adenopatías cervicales inferiores, mediastínicas e hiliares derechas de leve menor tamaño.